Informe de TC de tórax
Descripción de hallazgos: Traquea y bronquios permeables, de calibre normal. Parénquima pulmonar de estructura conservada, sin focos de condensación. El pequeño nódulo de 4 mm. del lóbulo superior izquierdo no presenta cambios al comparar con examen previo. Grandes vasos de trayecto y calibre conservado. Placa de ateroma calcificada en la pared aórtica. Corazón de tamaño normal. Pericardio sin alteraciones. Linfonodos hiliares y mediastínicos normales.
Impresión: Pequeño nódulo pulmonar en el lóbulo superior izquierdo sin cambios al comparar con estudio anterior.